TC de tórax

Hallazgos:
Árbol traqueo-bronquial principal permeable. No se observa nódulos pulmonares de carácter sospechoso. Superficies pleurales y pericárdica sin alteraciones. Corazón de tamaño normal. Grandes vasos mediastínicos de calibre y trayecto normales. No se observa linfonodos mediastínicos ni hiliares aumentadas de tamaño. Esqueleto torácico sin lesiones traumáticas ni infiltrativas evidentes.

Impresión:
Examen sin evidencias de diseminación torácica de primario conocido.